TC de tórax

Hallazgos:
Examen técnicamente adecuado, con buena opacificación de la arteria pulmonar y sus ramas. No se observan defectos de llene en el árbol arterial pulmonar compatibles con trombos. Tronco de la arteria pulmonar de 29 mm de diámetro. Cámaras cardiacas de tamaño conservado, con relación VD/VI menor a 1. Mínimo derrame pericárdico. Calcificaciones en plano valvular aórtico y en arterias coronarias. Grandes vasos mediastínicos de calibre conservados. Múltiples placas de ateromas calcificados en arco aórtico, vasos supraaórticos y aorta descendente. No se observan linfonodos mediastínicos aumentados de tamaño. Leve a moderado derrame pleural bilateral, algo mayor a derecha, asociado a placas pleurales calcificadas izquierdas. Árbol traqueo-bronquial principal permeable. Múltiples bandas atelectásicas bilaterales, mayor en lóbulos inferiores. No se observan focos de condensación. Opacidad nodular en vidrio esmerilado, mal definida, de 15 mm en el segmento posterior de lóbulo superior derecho (imagen 130). Otra opacidad nodular en vidrio esmerilado de 5 mm en el segmento lateral del lóbulo medio (imagen 141). En esqueleto torácico se observa la quinta costilla izquierda de aspecto displásica. Cambios degenerativos dorsales. Incidentalmente los segmentos visibles del hígado se observan de contornos nodulares y de cisuras amplias. Múltiples imágenes hipodensas hepáticas de aspecto quísticas.

Impresión diagnóstica:
Examen sin evidencias de tromboembolismo pulmonar. Leve a moderado derrame pleural bilateral. Calcificaciones pleurales izquierdas, inespecíficas. Mínimo derrame pericárdico. Opacidades nodulares en vidrio esmerilado en lóbulo superior derecho y otro en el lóbulo medio, que puede estar en contexto de cuadro inflamatorio infeccioso. Se sugiere controlar. Ateromatosis aórtica, vasos supra aórticos y coronarias. Signos de daño hepático crónico.